TC DE TÓRAX

ANTECEDENTES:
Sepsis sin foco. Se compara con TC de tórax del 25-02-1019.

HALLAZGOS:
Tráquea y bronquios principales permeables. Tubo endotraqueal con extremo distal a 44 mm de la carina. Bronquios engrosados de forma bilateral, mayor a derecha, con algunos tapones mucosos en segmentos basales del lóbulo inferior derecho. Alteración de arquitectura pulmonar caracterizada por extensas áreas de baja densidad, sugerente de bronquiolitis obliterativa. Bronquiectasias y atelectasias del lóbulo medio e inferior derecho. Atelectasia del segmento basal posterior del lóbulo inferior izquierdo sin cambios. Focos de relleno alveolar en el lóbulo medio, lóbulo inferior derecho y en el segmento posterior del lóbulo superior derecho de menor tamaño que en estudio previo. No se ha agregado nuevos focos de condensación. Leve a moderado derrame pleural bilateral, sin cambios. Corazón de tamaño normal. Leve derrame pericárdico. Adenopatía mediastínica prevascular de menor tamaño, actualmente mide 8 mm (en examen previo medía 11 mm). Resto sin cambios.

IMPRESIÓN:
Extensa alteración de la vía aérea y el parénquima pulmonar en patrón de bronquiolitis obliterativa crónica. Focos de relleno alveolar derechos de leve menor cuantía. Derrame pleural bilateral y pericardico sin cambios. Adenopatía mediastínica anterior derecha, de menor tamaño. Atelectasia cicatricial del lóbulo medio y lóbulo inferior derecho.